Informe de TC de tórax

Descripción de hallazgos:
Vía aérea principal permeable. Ha aparecido un nódulo pulmonar sólido peribroncovascular en el segmento basal anterior del lóbulo inferior derecho de 9 mm. Otras opacidades nodulares peribroncovasculares sólidas con tenue halo en vidrio esmerilado del examen previo están presentes, algunas de mayor tamaño. También se observa engrosamiento septal liso pulmonar bilateral y vidrio esmerilado peribroncovascular, mayor a izquierda. Leve derrame pleural bilateral. Catéter central izquierdo con extremo distal en vena cava superior. Grandes vasos mediastínicos de calibre normal. Corazón de tamaño normal. Leve cantidad líquido pericárdico. No se observaron adenopatías. Sin lesiones óseas de carácter agresivo.

Impresión:
Mayor tamaño y número de los nódulos pulmonares bilaterales, pudieran ser de origen infeccioso / fúngico. Engrosamiento septal bilateral, puede traducir edema o ser de origen inflamatorio. Leve derrame pleural bilateral mínimo derrame pericárdico.